TOMOGRAFÍA COMPUTADA DE TÓRAX
HALLAZGOS: Árbol tráqueo-bronquial principal permeable. Grandes vasos mediastínicos de trayecto y calibre normal. Pulmones bien insuflados, sin imágenes de condensación. Se identifica varios nódulos pulmonares sólidos (al menos 10) menores de 10 mm de diámetro, algunos adosados a la superficie pleural con aspecto de linfonodos y otros intraparenquimatosos. No se observa derrame pleural. Linfonodo mediastínico aortopulmonar aumentado de tamaño. Linfonodos hiliares bilaterales aumentados de tamaño Corazón de tamaño normal.
IMPRESIÓN DIAGNÓSTICA: Adenopatías hiliares bilaterales y mediastínica aortopulmonar. Nódulos pulmonares solidos de naturaleza indeterminada. Hallazgos compatibles con Sarcoidosis